Tomografía computada de tórax
Hallazgos: Árbol traqueo-bronquial principal permeable. Patrón reticular intralobulillar bilateral de distribución apico-basal, de predominio bibasal, asociado a leve panalización bibasal. No observo focos de condensación. Leve enfisema pulmonar. Nódulo calcificado de 8 mm en el segmento basal posterior izquierdo. Superficies pleurales y pericardio sin alteraciones. Corazón de tamaño normal. Grandes vasos mediastínicos de trayecto y calibre normales. Placas de ateroma calcificado en arco aórtico y vasos coronarios. No se observan linfonodos mediastínicos aumentados de tamaño. Se identifican al menos dos adenopatías hiliares izquierdas calcificadas . Esqueleto torácico sin lesiones traumáticas ni infiltrativas evidentes.
Impresión: Enfermedad pulmonar difusa compatible fibrosis pulmonar con patrón tipo UIP. Leve enfisema pulmonar. Adenopatías hiliares izquierdas calcificadas, inespecíficas. Ateromatosis aorto-coronaria.